INFORME DE TC DE TÓRAX

DESCRIPCIÓN DE HALLAZGOS:
Árbol traqueo-bronquial principal permeable. Persiste enfermedad pulmonar difusa caracterizada por vidrio esmerilado parcheado como elemento de fibrosis, acompañado de bronquiectasias y bronquiolectasias por tracción, de distribución tanto peribroncovascular como periférica, con predominio en los lóbulos inferiores. Esto se acompaña de opacidades reticulares y patrón de atenuación en mosaico pulmonar bilateral, más acentuado en los lóbulos superiores. No se observa panalización. Impresiona haber progresión del compromiso respecto de examen previo, especialmente en el pulmón izquierdo. Algunos nódulos calcificados, benignos, el mayor de 7 mm en el segmento basal lateral izquierdo. No se observa derrame pleural ni pericárdico. Corazón de tamaño normal. Aorta ascendente de calibre aumentado, mide 40 mm. Tronco de la arteria pulmonar de calibre normal, mide 28 mm. Ateromatosis aortica y de vasos supraaórticos. No se observa linfonodos mediastínicos aumentados de tamaño. Linfonodo subcarinal calcificado. Esqueleto torácico sin lesiones infiltrativas evidentes. Secuelas de fracturas costales derechas. Acentuados cambios degenerativos en columna dorsolumbar.

IMPRESIÓN:
Enfermedad pulmonar intersticial, inconsistente con UIP, sugerente de neumonitis por hipersensibilidad, con signos de progresión. Ateromatosis aortica y de vasos supraaorticos. Dilatación de aorta ascendente.